Informe de TC de tórax
Hallazgos: Árbol traqueobronquial principal permeable. No se identifican focos de condensación ni nódulos sospechosos. Se mantienen las finas bandas atelectásicas en ambos lóbulos inferiores y en la língula. No se observa derrame pleural ni neumotórax. Corazón de tamaño normal, sin derrame pericárdico. Grandes vasos mediastínicos de calibre normal. El tronco de la arteria pulmonar mide 22 mm. No se observan adenopatías mediastínicas. Lesión esclerótica del 7° arco costal anterior derecho, sin cambios. Se mantienen sin variación las lesiones hipodensas de los cuerpos vertebrales de T2 y T11. Foco de enostosis en el cuerpo vertebral de T3.
Impresión diagnóstica: Sa